Informe de TC de tórax

Hallazgos:
Traquea y bronquios principales permeables. Extenso foco de condensación que compromete todo el lóbulo superior derecho. Derrame pleural moderado en el seno costofrénico posterior derecho que impresiona loculado. Algunos focos de relleno alveolar de menor tamaño en ambos lóbulos inferiores. Adenopatías mediastínicas paratraqueales bilaterales, subcarinales, prevasculares y paracardíacas, de hasta 20 mm, algunas con centro hipodenso. Aorta permeable y de calibre normal. Corazón de tamaño normal.

Impresión:
Condensación del lóbulo superior derecho asociada a derrame pleural derecho loculado. Adenopatías mediastínicas.